Descripción de hallazgos:
Árbol traqueobronquial principal permeable. Ascenso del hemidiafragma derecho. Persisten numerosos nódulos pulmonares bilaterales, la mayoría sin variaciones significativas de tamaño, excepto un nódulo del segmento posterior del lóbulo superior derecho que ha aumentado de 16 a 20 mm (imagen 139). Superficies pleurales y pericardio sin alteraciones. No se observa derrame pleural. Corazón de tamaño normal. Placas ateromatosas calcificadas a nivel del cayado aórtico, complejas en aorta descendente. Ateromatosis coronaria. Las venas yugular interna y braquiocefálica izquierdas se representa como trayecto filiforme sin flujo, compatible con trombosis antigua. No se observa linfonodos mediastínicos, axiales ni supraclaviculares aumentados de tamaño. Esqueleto torácico sin lesiones destructivas evidentes. Catéter de reservorio en zona pectoral derecha, con su extremo en la vena cava superior. Nódulo tiroideo izquierdo, sin cambios respecto a examen previo,

Impresión diagnóstica:
Nódulos pulmonares bilaterales, uno de ellos en el lóbulo superior derecho de mayor tamaño. Ateromatosis aorto-coronaria. Resto sin variaciones significativas.